TC de tórax
Hallazgos: Pulmones adecuadamente insuflados en decúbito - prono. Árbol tráqueo bronquial principal permeable. Clips quirúrgicos a nivel de bronquios en segmentos basales derechos asociados a secuelas de lobectomía inferior derecha. No se visualizan imágenes de condensación ni nódulos soapechosos. Superficies pleurales y pericardio sin alteraciones. Corazón de tamaño normal. No se observan linfonodos mediastínicos aumentados de tamaño. Signos de espondilosis multisegmentaria en cuerpos vertebrales dorsales, resto de esqueleto torácico sin lesiones traumáticas ni infiltrativas.
Impresión: Signos de lobectomía inferior derecha.